TC de tórax

Hallazgos:
Tráquea y bronquios fuentes permeables. Se ha retirado la cánula de traqueostomía persistiendo el trayecto aéreo hasta el plano cutáneo. Ocupación completa por contenido hipodenso de los bronquios para el segmento lateral de la língula y lóbar inferior izquierdo, con atelectasia completa de este lóbulo. ocupación parcial del bronquio lobar inferior derecho. Reexpansión parcial de la atelectasia del lóbulo inferior derecho. Pequeñas impactaciones mucosas en bronquios segmentarios para el segmento posterior de lóbulo superior derecho que determina atelectasia subsegmentaria. Marcada disminución del derrame pleural derecho siendo actualmente leve. El derrame pleural izquierdo ha disminuido discretamente de cuantía, siendo aún moderado, actualmente impresiona con signos de organización. Grandes vasos del mediastino de calibre conservado. Calcificaciones parietales aórticas y en troncos supraaórticos. Corazón aumentado de tamaño. Calcificaciones en arterias coronarias. No se observa derrame pericárdico. Pequeña adenopatía hiliar derecha de 11 mm. No se observa adenopatías mediastínicas. no se observa lesiones óseas traumáticas ni destructivas. Marcada espondilosis dorsal con formación de puentes óseos. Se ha retirado catéter epicutáneo subclavio derecho. Catéter venoso yugular derecho con extremo distal en vena cava superior. Sonda enteral avanzada a abdomen.

Impresión diagnóstica:
Derrame pleural izquierdo moderado, con signos de organización. Marcada disminución de derrame pleural derecho, actualmente leve. Atelectasia lobar inferior izquierda y subsegmentaria superior derecha. Pequeña adenopatía hiliar derecha. Ateromatosis aortocoronaria.